Hallazgos: Árbol traqueo-bronquial principal permeable. Pulmones adecuadamente insuflados, sin imágenes de condensación ni nódulos. Engrosamiento septal liso bilateral, de preferencia perihiliar y en los segmentos basales de ambos lóbulos inferiores asociado a vidrio esmerilado de similar distribución, más acentuado en el hilio pulmonar derecho. Dos lesiones quísticas de hasta 13 mm en la língula, inespecíficas. Atelectasias subsegmentarias basales bilaterales. Superficies pleurales y pericardio sin alteraciones. Corazón de tamaño normal. Grandes vasos mediastínicos de trayecto y calibre normales. Ateromatosis aorto-coronaria y de vasos supraaórticos. No se observan linfonodos mediastínicos aumentados de tamaño. Esqueleto torácico sin lesiones. Pequeña hernia de Bochdalek basal posterior izquierda.
Impresión: Signos de congestión pulmonar. Lesiones quísticas de la língula, inespecíficas. Atelectasias subsegmentarias bilaterales. Ateromatosis aorto-coronaria y de vasos supraaórticos.